Descripción de hallazgos:
Vía aérea principal permeable. No se observa focos de condensación. Pequeños nódulos pulmonares de hasta 3 mm en el lóbulo medio y segmento basal lateral del lóbulo inferior derecho. No se observa derrame pleural. Grandes vasos mediastínicos de trayecto y calibre conservados. Corazón de tamaño normal. Linfonodos mediastínicos de tamaño normal. Dilatación del esófago, con contenido líquido. Esqueleto óseo torácico sin lesiones destructivas. Imagen hipodensa de bordes bien definidos en el cuerpo esternal de 15 mm de aspecto no agresivo.

Impresión diagnóstica:
Pequeños nódulos pulmonares derechos de naturalea indeterminada.